Descripción de hallazgos: Árbol tráqueo-bronquial principal permeable. Pulmones regularmente insuflados, sin sombras de condensación Nódulo pulmonar de 3 mm en el segmento basal lateral del lobulo inferior derecho Derrame pleural.derecho de moderada cuantía con atelectasia pasiva de segmento basal posterior derecho. Linfonodos mediastínicos , prevasculares, paracardiacos y esofágicos inferiores, el mayor de ellos de aproximadamente 10 mm. Corazón de tamaño normal. Grandes vasos mediastínicos de trayecto y calibre normal.
Impresión: Pequeño nódulo pulmonar derecho de aspecto inespecífico. Derrame pleural derecho moderado